Tomografía computada de tórax
Hallazgos: Árbol traqueo-bronquial principal permeable. Pulmones adecuadamente insuflados, sin imágenes de condensación ni nódulos sospechosos. Atelectasias subsegmentarias del lóbulo medio, basal izquierda y língula. Superficies pleurales sin alteraciones. Corazón de tamaño normal. Ha aparecido leve cantidad de líquido pericárdico. Grandes vasos mediastínicos de trayecto y calibre normales. Calcificaciones parietales del arco aórtico. No se observa adenopatías. Hemangioma del cuerpo vertebral de T7, sin cambios respecto a estudio previo. Cambios degenerativos de la columna dorsal. No se observan lesiones traumáticas ni destructivas del esqueleto torácico.
Impresión diagnóstica: Leve derrame pericárdico.